Informe de TC de tórax

Hallazgos:
Examen técnicamente adecuado, con buena opacificación de la arteria pulmonar y sus ramas. Se observan defectos de llene centrales en el árbol arterial pulmonar, compatibles con trombos agudos con oclusión parcial, en las ramas para los segmentos basales posterior y lateral del lóbulo inferior derecho y del segmento ápico posterior del lóbulo superior izquierdo, y sin de la rama para el lóbulo inferior izquierdo con extensión a las ramas para los segmentos superior y basal lateral del uréter izquierdo. Tronco de la arteria pulmonar de 22 mm de diámetro. Cámaras cardiacas de tamaño conservado, con relación VD/VI < 1. Grandes vasos mediastínicos sin alteraciones. No se observan linfonodos mediastínicos aumentados de tamaño. Superficies pleurales y pericardio sin alteraciones. Árbol traqueo-bronquial principal permeable. Opacidades en vidrio esmerilado en los segmentos posteriores basales bilaterales, de predominio a derecha. No se identifica imágenes de condensación ni nódulos. Esqueleto torácico sin lesiones traumáticas ni infiltrativas evidentes.

Impresión diagnóstica:
Tromboembolismo pulmonar agudo bilateral, si sobrecarga ventricular derecha. Los hallazgos descritos en el parénquima pulmonar pueden estar en el contexto de hipoperfusión secundaria.